TC de tórax

Hallazgos:
Tráquea y bronquios permeables. Moderado engrosamiento bronquial bilateral, mayor en el lóbulo inferior izquierdo, con secreciones endobronquiales. Opacidades peribronquiales y nódulos centrolobulillares en los lóbulos superiores, algunos con morfología de árbol en brote. Bandas atelectásicas subsegmentarias basales izquierdas. Nódulo de 5 mm en el lóbulo inferior derecho (imagen 191). Nódulo de 4 mm basal derecho (imagen 208). No se observa derrame pleural. Aorta torácica y arteria pulmonar de calibre conservado. Corazón de tamaño normal. No se observan adenopatías mediastínicas o hiliares. Linfonodos cervicales inferiores y axilares normales. Hernia hiatal por deslizamiento. Estructura ósea sin lesiones destructivas o infiltrativas.

Impresión:
Nódulos pulmonares derechos inespecíficos. Signos inflamatorios bronquiales y de bronquiolitis infecciosa.